TC DE TÓRAX
HALLAZGOS: Traqueostomía, bien posicionada, a 64 mm de la carina. Vía aérea principal permeable. Secreciones en bronquio lobar inferior derecho. Atelectasia parcial de los lóbulos inferiores. No han aparecido focos de condensación. Leve derrame pleural derecho, actualmente no loculado, con leve realce de las hojas pleurales. Drenaje pleural derecho con extremo distal en el receso posterobasal del espacio pleural. Derrame pleural izquierdo moderado, de mayor cuantía, sin signos de organización. Neumotórax derecho leve a moderado, en contexto postquirúrgico. Ha disminuido significativamente de tamaño la colección líquida de partes blandas intramuscular cervical inferior y supraclavicular derecha; a izquierda las colecciones intramusculares persisten, de leve menor tamaño. A derecha se observa un fino drenaje en el espesor de la colección pectoral mayor, a izquierda el drenaje se orienta más bien alrededor de la glándula tiroides. Se ha reposicionado el catéter de central cuyo extremo estaba en el cayado de la vena ácigos, actualmente en vena cava superior. Se ha retirado los drenajes mediastínicos. La colección paraesofágica inferior derecha prácticamente se ha resuelto, sólo persiste leve aumento de densidad del tejido adiposo a este nivel. Moderado enfisema de partes blandas toracoabdominal derecho y mínimo neumomediastino anterior basal derecho, también en contexto postquirúrgico. El resto del estudio no presenta cambios significativos que consignar.